Informe de TC de tórax
Descripción de hallazgos: Vía aérea principal permeable. No se observa focos de condensación, ni nódulos sospechosos. Persisten las placas pleurales de la región diafragmática derecha, sin variaciones respecto al estudio previo. Placa pleural izquierda no calcificada. No se observa derrame pleural ni pericárdico. Corazón de tamaño normal. Grandes vasos mediastínicos de trayecto y calibre conservado. El tronco de la arteria pulmonar mide 25 mm. Pequeñas placas de ateromas calcificadas en el arco aórtico. No se observan adenopatías mediastínicas. No se observa lesiones óseas traumáticas ni destructivas, en el esqueleto óseo visualizado. Midiendo lipoma suprarrenal izquierdo.
Impresión: Placas pleurales sin cambios significativos respecto a estudio previo. Ateromatosis aórtica.